Tomografía computada de tórax
Descripción de hallazgos: Examen limitado por artefacto de movimiento respiratorio. Árbol tráqueo-bronquial principal permeable. No se observa imágenes de condensación. Nódulo sólido de 6 mm, de ubicación subpleural en el segmento basal lateral del lóbulo inferior izquierdo (imagen 192). Superficies pleurales y pericardio sin alteraciones. Corazón de tamaño normal. Grandes vasos mediastínicos de trayecto y calibre conservado, elongados. No observo linfonodos mediastínicos mayores a 10 mm. Adenopatía axilar derecha, de 15 mm. Esqueleto torácico sin evidencias de lesiones óseas traumáticas ni destructivas.
Impresión diagnóstica: Nódulo pulmonar basal izquierdo, de naturaleza indeterminada. Adenopatía axilar derecha, inespecífica.